Informe de TC de tórax
Hallazgos: Vía aérea principal permeable. Extensos focos de condensación y vidrio esmerilado periféricos y peribroncovasculares en todos los lóbulos pulmonares, en los lóbulos superiores predomina el vidrio esmerilado con patrón en empedrado y en los inferiores el patrón de condensación con componente perilobulillar. No identifico nódulos sospechosos. Tampoco derrame pleural ni neumotórax. Corazón aumentado tamaño de forma global. Sin derrame pericárdico significativo. Grandes vasos mediastínicos de trayecto normal. Tronco de la arteria pulmonar de 30 mm. No se observan adenopatías mediastínicas. Esqueleto torácico sin lesiones de aspecto agresivo. Hígado con disminución difusa de su densidad.
Impresión: Neumonía multifocal con patrón altamente sugerente de COVID 19. Cardiomegalia global. Leve dilatación del tronco arteria pulmonar. Esteatosis hepática.